INFORME DE TC DE TÓRAX

HALLAZGOS:
Nódulo en mediastino anterior, de densidad heterogénea con posibles áreas de calcificación amorfa, ubicada anterior al tracto de salida del VD con el cual muestra un adecuado plano de clivaje. Dicha lesión presenta un diámetro de 27 por 36 mm. No observo otras lesiones mediastínicas. Aorta y arteria pulmonar de calibre normales. No hay derrame pleural ni pericárdico. Tráquea y bronquios principales permeables. Múltiples nódulos pulmonares de entre 3 y 4 mm en ambos campos (imagen 134, 84, 61, 37, 36, 46, 59). Mínimo enfisema pulmonar. No observo lesiones óseas destructivas. Reservorio de quimioterapia en pared torácica superior derecha con extremo distal del catéter en vena cava superior.